Tomografía computada de tórax
Descripción de hallazgos: Examen con buena opacificación de la arteria pulmonar y sus ramas. No se observan defectos de llenado en el árbol arterial pulmonar compatibles con trombos. Tronco de la arteria pulmonar de 22 mm de diámetro. Cámaras cardiacas de tamaño conservado, con relación VD/VI < 1. Placas de ateroma calcificadas y no calcificadas en arterias coronarias, aorta, vasos supraórticos y principales ramas abdominales. Linfonodos mediastínicos de tamaño normal. No se observa derrame pleural, finas atelectasias bibasales, pericardio sin alteraciones. Tráquea y bronquios fuentes permeables. Tapones mucosos en bronquios segmentarios y subsegmentarios de lóbulos inferiores. Enfisema centrolobulillar moderado y paraseptal leve. Opacidades reticulares de distribución dependiente, que pudiesen ser posicionales, sin embargo se asocian a pequeñas bronquielectasias en la base izquierda. No se observan imágenes de condensación ni nódulos. Esqueleto torácico sin lesiones de aspecto infiltrativo. Secuelas de fracturas costales anteriores.
Impresión diagnóstica: Examen sin evidencias de tromboembolismo pulmonar. Enfisema pulmonar moderado. Ateromatosis aortocoronaria y supraórtica.